Informe de TC de tórax
Descripción de hallazgos: Vía aérea principal permeable. Extenso vidrio esmerilado pulmonar, focos de relleno alveolar y engrosamiento septal bilaterales difusos, de predominio perihiliar. Se asocia a nódulos de predominio apical y basal, con cavitación en los segmentos basales de ambos lóbulos inferiores. Quiste de 15 mm en el segmento posterior del LSD. No se observa derrame pleural ni pericárdico. Corazón de tamaño aumentado, con dilatación de las cavidades derechas. Dilatación del tronco de la arteria pulmonar de hasta 40 mm. Resto de los grandes vasos mediastínicos de calibre normal, permeables. Adenopatías paratraqueal inferior derecha, hiliares e interlobares bilaterales de hasta 12 mm. No se observa lesiones óseas traumáticas ni destructivas.
Impresión: Extenso vidrio esmerilado, focos de relleno alveolar y nódulos bilaterales, algunos de ellos cavitados, de aspecto inflamatorio - infeccioso (agente oportunista), posiblemente con neoplasia asociada (sarcoma). Adenopatías hiliares y mediastínicas bilaterales Signos de hipertensión pulmonar. Cardiomegalia, con dilatación de cámaras derechas.